Informe de TC de tórax

Hallazgos:
Árbol tráqueo-bronquial principal permeable. Grandes vasos mediastínicos de trayecto y calibre normales. No se observa derrame pleural. Engrosamiento difuso del intersticio axial y persistencia de múltiples nódulos bilaterales, los que presentan mayor tamaño respecto a último TC. Se comparan los nódulos ubicados en los siguientes segmentos: SEGMENTO 05/09/2011 05/12/2011 30/01/2012 02/04/2012 Posterior del lóbulo inferior derecho 6.1 mm 7.6 mm 8.6 9,3 Superior del lóbulo inferior izquierdo 6.0 mm 7,0 mm 8.1 8,1 Lateral del lóbulo inferior izquierdo 5.0 mm 6.5 mm 6.7 7,5 No se observan focos de consolidación pulmonar. Superficies pleurales normales. Corazón de tamaño normal. Linfonodo paratraqueal inferior derecho de 7 mm de diámetro menor sin cambio respecto a examen previo.

Impresión:
Compromiso pulmonar difuso sin variaciones significativas. Nódulos pulmonares con leve aumento de tamaño al comparar con estudio previo.